Hallazgos: Árbol traqueo-bronquial principal permeable. Engrosamiento bronquial difuso. No se observa imágenes de condensación. Opacidad nodular de 8 mm en el segmento medial del lóbulo medio (imagen 160). Otros pequeños nódulos pulmonares bilaterales de menos de 4 mm. Severo enfisema pulmonar de predominio centrolobulillar bilateral. Superficies pleurales y pericardio sin alteraciones. Corazón de tamaño normal. Grandes vasos mediastínicos de calibre y trayecto normales, ateromatosis cálcica de la aorta, coronarias y vasos supraaórticos, con mayor compromiso de segmento proximal de la arteria subclavia izquierda. No se observa linfonodos mediastínicos mayores de 10 mm. Acuñamiento del cuerpo vertebral T12, con adecuado alineamiento del muro posterior vertebral. Osificación del ligamento longitudinal anterior vertebral, sugerente de DISH. Nódulos tiroideos bilaterales, el mayor a derecha calcificado de 11 mm. Reservorio de quimioterapia en pared torácica derecha con extremo distal de catéter en vena cava superior.
Impresión: Nódulos pulmonares bilaterales, de naturaleza indeterminada. Severo enfisema pulmonar. Ateromatosis cálcica de la aorta, coronarias y de vasos supraaórticos. Nódulos tiroideos. Acuñamiento vertebral dorsal inferior.